TC DE TÓRAX
HALLAZGOS: El árbol tráqueo bronquial principal se observa permeable. Pequeño tapón mucoso en el bronquio subsegmentario del lóbulo inferior izquierdo. No se observa linfonodos mediastínicos aumentados de tamaño y pequeño linfonodo paracardíaco derecho de aproximadamente 5 mm. de diámetro. Las estructuras vasculares mediastínicas no presentan alteraciones. En el remanente tímico hay un pequeño nódulo pulmonar calcificado de aspecto benigno en el lóbulo superior izquierdo. Linfonodo hiliar derecho de aproximadamente 13 mm. de diámetros, sin cambios con respecto a controles previos. No se observan lesiones óseas. No se observa linfonodos mediastínicos aumentados de tamaño.
IMPRESIÓN DIAGNÓSTICA: Examen sin cambios significativos con respecto a controles previos.